TOMOGRAFÍA COMPUTADA DE TÓRAX
HALLAZGOS: Vía aérea central permeable. Pulmones adecuadamente insuflados. No identifico focos de condensación. Nódulo subsólido de 7 mm. en segmento posterior del LSD (imagen 95). Además se observan otras imágenes nodulares de 4 mm o menos. Nódulos calcificados a izquierda sin significado patológico. Atelectasias subsegmentarias en língula y ambos lóbulos inferiores. Opacidades centrolobulillares en vidrio esmerilado en ambos lóbulos superiores. Trazas de enfisema centroacinar. Leve retículo periférico posterior que cede parcialmente en prono. No observo derrame pleural ni neumotórax. Corazón de tamaño normal, sin derrame pericárdico. Grandes vasos mediastínicos de trayecto y calibre normales. Ateromatosis calcificada de la aorta y vasos supraaórticos. No identifico linfonodos mayores a 10 mm. Algunos linfonos mediastinicos calcificados. Osteopenia difusa. Acuñamiento anterior de los cuerpos de T11 y T12. No identifico lesiones óseas de aspecto agresivo.
IMPRESIÓN: Bronquiolitis respiratoria y trazas de enfisema centroacinar, en contexto de enfermedad relacionada al tabaco. Pequeño nódulo subsólido en lóbulo superior derecho, inespecífico. Leve retículo subpleural bilateral que se sugiere controlar en 6-12 meses.